Informe de TC de tórax

Hallazgos:
Árbol tráqueo-bronquial principal permeable. Grandes vasos mediastínicos de trayecto y calibre normal. Calcificaciones parietales de la aorta torácica. Moderado enfisema centrolobulillar y paraseptal de predominio en lóbulos superiores. Sin sombras de condensación. Pequeño nódulo de 3 mm en segmento lateral del LMD. No se observa derrame pleural. No se observa linfonodos mediastínicos aumentados de tamaño. Corazón de tamaño normal.

Impresión diagnóstica:
Moderado enfisema pulmonar. Pequeño nódulo pulmonar de naturaleza indeterminada. Ateromatosis calcica de aorta torácica.